TOMOGRAFÍA COMPUTADA DE TÓRAX
HALLAZGOS: Tráquea y bronquios principales permeables, de calibre normal. Parénquima pulmonar de estructura normal con focos de condensación en los lóbulos inferiores y de vidrio esmerilado peribronquial bilateral. No se observa derrame pleural. Grandes vasos de trayecto normal. La aorta ascendente mide 29 mm y la descendente 21 mm. Aumento de calibre del tronco de la arteria pulmonar, mide 35 mm. Corazón de tamaño normal. Moderado derrame pericárdico. Linfonodos mediastínicos, hiliares y parietales normales. Vía venosa insinuada en vena cava superior.
IMPRESIÓN: Focos de condensación y en vidrio esmerilado sospechosos de un compromiso infeccioso. Moderado derrame pericárdico. Aumento de calibre del tronco de la arteria pulmonar.